Hallazgos: Adquisición en espiración. Vía aérea principal permeable, con secreciones en el lumen de la tráquea. Leve derrame pleural bilateral, algo mayor a derecha. Atelectasia parcial de los lóbulos inferiores. Opacidades en vidrio esmerilado bilaterales de predominio a derecha, que pueden estar dado. Hipoinsuflación. Nódulos de 4 y 5 mm en el segmento apicoposterior de lóbulo superior izquierdo (imágenes 47 y 55). Grandes vasos mediastínicos permeables y de calibre conservado. Corazón de tamaño normal. Extensas calcificaciones en arterias coronarias. Linfonodo prevascular izquierdo de 8 mm. No se observan otras linfonodos mediastínicos o hiliares aumentadas de tamaño. Catéter yugular derecho, con extremo distal en vena cava superior. Esqueleto torácico sin lesiones infiltrativas.
Impresión: Leve derrame pleural bilateral. Pequeños nódulos pulmonares izquierdos, de naturaleza indeterminada. Ateromatosis coronaria.